Descripción de hallazgos: Examen subóptimo, con regular opacificación de la arteria pulmonar y sus ramas. En este contexto no se observan defectos de llene en el árbol arterial pulmonar compatibles con trombos. Tronco de la arteria pulmonar de 24 mm de diámetro. Cámaras cardiacas de tamaño conservado, con relación VD/VI < 1. Calcificaciones parietales de vasos coronarios Grandes vasos mediastínicos sin alteraciones. Ateromatosis aórtica y de vasos supraaórticos. Linfonodos mediastínicos levemente aumentados de tamaño. Superficies pleurales y pericardio sin alteraciones. Árbol traqueo-bronquial principal permeable. Aumento de densidad de las opacidades pulmonares bilaterales, con similar tamaño y extensión. Afectan alrededor del 50% del volumen total del parénquima pulmonar Esqueleto torácico sin lesiones.
Impresión diagnóstica: Examen con regular opacificación de la arteria pulmonar, en estas condiciones, no se evidencian hallazgos sospechosos de tromboembolismo pulmonar. Aumento de densidad de las opacidades pulmonares bilaterales.